TC DE TÓRAX
HALLAZGOS: Árbol traqueo-bronquial principal permeable, con algunas secreciones mucosas en el bronquio principal izquierdo. No se identifican imágenes de condensación ni nódulos de carácter sospechoso. Nódulo de 2 mm (imagen 167) en el segmento basal posterior del lóbulo inferior izquierdo. Nódulo parcialmente calcificado de 7 mm en el segmento basal posterior del lóbulo inferior derecho (imagen 199). Moderado enfisema centrolobulillar y paraseptal, con formación de bulas apicales, de mayor tamaño a izquierda. Banda parenquimatosa retráctil hacia el segmento apical del lóbulo superior derecho. Atelectasias subsegmentarias en ambos lóbulos inferiores, lóbulo medio y língula. No se observa derrame pleural, neumotórax ni neumomediastino. Pericardio sin alteraciones. Corazón de tamaño normal. Grandes vasos mediastínicos de trayecto y calibre normales. Placas de ateroma calcificadas en la aorta y en el origen de los vasos supraaórticos. Linfonodos pretraqueales de hasta 7 mm. No se identifica linfonodos mediastínicos mayores de 10 mm. Engrosamiento parietal focal y concéntrico del tercio inferior del esófago torácico, con un área espontáneamente hiperdensa hacia el aspecto anterior de la pared. Presenta contenido hidroaéreo hacia proximal. Esqueleto torácico sin lesiones traumáticas ni infiltrativas evidentes. Vesícula moderadamente distendida, con cálculos calcificados.
IMPRESIÓN: Engrosamiento parietal focal concéntrico del tercio inferior del esófago que impresiona tener un origen inflamatorio, con pequeña imagen puntiforme en el espesor de la pared esofágica que puede corresponder a un cuerpo extraño. No se puede descartar origen neoplásico del engrosamiento parietal. Se sugiere estudio endoscópico. Nódulo pulmonares bilaterales, de naturaleza indeterminada. Moderado enfisema pulmonar. Ateromatosis aórtica. Colecistolitiasis.